Hallazgos:
Catéter de hemodiálisis yugular izquierdo con extremo distal en vena cava superior Árbol tráqueo-bronquial principal permeable. Grandes vasos mediastínicos de trayecto y calibre normal. Pulmones hipoinsuflado, con bandas atelectásicas basales derechas. Importante disminución de tamaño de los focos de condensación de los lobulos inferiores. Pequeño nódulo en el segmento superior del lóbulo inferior del pulmón derecho, de 3 mm , de aspecto inespecífico. Derrame pleural derecho leve. No se observa linfonodos mediastínicos aumentados de tamaño. Corazón de tamaño normal. Grandes vasos mediastínicos de trayecto y calibre normal. Imagen sugerente de trombo en vena yugular interna derecha.

Impresión diagnóstica:
Focos neumónicos bibasales con signos de regresión en comparación con estudio previo. Derrame pleural derecho leve. Bandas atelectásicas basales derechas. Imagen sugerente de trombo en vena yugular interna derecha.